Tomografía computada de tórax

Hallazgos:
Pulmones hipoinsuflados. Vía aérea principal permeable. Leve engrosamiento bronquial. Mayor tamaño de los nódulos pulmonares sólidos bilaterales de distribución aleatoria. Los de mayor tamaño en el segmento anterior del lóbulo superior derecho de 31 mm, que contacta la pleura mediastínica (antes 15 mm; imagen 90) y en el segmento basal posterior del lóbulo inferior derecho de 20 mm (antes 13 mm; imagen 146). No se identifica derrame pleural ni pericárdico. Leve cardiomegalia. Ateromatosis aórtica. No se observan linfonodos mayores de 10 mm. Tiroides aumentada de tamaño con nódulos bilaterales, sin cambios.

Impresión diagnóstica:
Mayor tamaño de los nódulos pulmonares bilaterales compatibles con metástasis.